Informe de TC de tórax
Hallazgos: Arbol traqueobronquial principal permeable. Los segmentos basales de ambos lóbulos inferiores muestran foco de condensación periférico, asociado a disminución de volumen e impactación mucosa de los bronquios segmentarios correspondientes. Leve enfisema paraseptal en lóbulos superiores. Leve engrosamiento difuso de la pared de la tráquea, no de aspecto nodular, que alcanza 4 mm. Aorta torácica dilatada hasta 4,5 cm en la porción ascendente, calcificaciones de los velos aórticos, moderada ateromatosis del arco y la aorta descendente, con algunas placas de superficie irregular a este último nivel. Calcificaciones coronarias. Corazón aumentado de tamaño. Derrame pleural bilateral de leve cuantía. En el mediastino no se observan adenopatías. Esófago torácico levemente dilatado en forma difusa, con una sonda enteral en su interior. Ateromatosis de la aorta descendente. Dilatación de la aorta ascendente.
Impresión: Engrosamiento difuso de la pared traqueal. No se demostró lesión neoplásica intratorácica. Los focos de condensación y ocupación de lúmenes bronquiales bibasal puede corresponder a fenómenos de aspiración.